TC de tórax
Hallazgos: Tráquea y bronquios permeables. Tubo traqueal bien posicionado. Bandas atelectásicas en ambos lóbulos inferiores. Leve derrame pleural izquierdo asociado a condensación y atelectasia adyacente, posiblemente pasiva. Grandes vasos de trayecto y calibre conservado. Corazón de tamaño normal. Pericardio con leve cantidad de líquido. Linfonodos hiliares y mediastínicos normales. Sonda enteral avanzada a abdomen. Vía venosa bien posicionada.
Impresión: Leve derrame pleural izquierdo. Condensación y atelectasia en el lóbulo inferior asociado al derrame. Bandas atelectásicas basales bilaterales.